Hallazgos:
Árbol traqueo bronquial principal permeable. Foco de condensación en el ápice del pulmón izquierdo con bronquios dilatados en su interior compatible con cambios post actínicos. No se observan nódulos. Aorta y arteria pulmonar de calibre normal. Corazón de tamaño normal. No observo derrame pericárdico. No observo derrame pleural. Cambios quirúrgicos axilares. Edema subcutáneo axilar izquierdo En la zona operatoria se identifica una masa de 52 x 21 x 39 mm, alargada en sentido cefalocaudal. En los cortes disponibles no se demuestra diferencias de densidad con uso de contraste. No se observan adenopatías regionales

Impresión:
Sarcoma axilar izquierdo operado Cambios posquirúrgicos en pared torácica superolateral izquierda. Masa axilar izquierda que puede corresponder a una masa residual-fibrosa o recidiva. Pequeño foco de condensación apical pulmonar izquierdo secundario a radioterapia